Tomografía computada de tórax

Hallazgos:
Vía aérea central permeable. Parénquima pulmonar de volumen y arquitectura conservados. No observo imagen de condensación o nódulos. Superficies de la pleura, pericardio sin alteraciones. Corazón y vasos mediastínicos de calibre conservados. Timo de forma y tamaño normal para la edad. No observo lesión ósea destructiva.

Impresión:
Sin evidencia de diseminación torácica.